Informe de TC de tórax

Antecedentes clínicos:
Cardiopatía coronaria. CA gástrico. Neumonía. Insuficiencia renal crónica.

Descripción de hallazgos:
Tráquea y bronquios permeables. Algunos signos de edema intersticial caracterizado por engrosamiento de septos interlobulillares en las regiones inferiores. No se observan focos de condensación. Aumento atenuación en vidrio esmerilado en la língula. No se identifican nódulos mayores de 5 mm. Derrame pleural bilateral moderado mayor a izquierda, sin signos de tabicación. Aumento de calibre de la arteria pulmonar. Aorta torácica de trayecto y calibre normal. Corazón aumentado de tamaño. Electrodos marcapasos en aurícula y VD. Cambios postquirúrgicos de revascularización miocárdica. No se observan adenopatías hiliares o mediastínicas. Suturas metálicas esternales. Colelitiasis como hallazgo incidental.

Impresión diagnóstica:
Cardiomegalia. Algunos signos de edema intersticial. Derrame pleural bilateral moderado. Foco de aumento atenuación en vidrio esmerilado en el lóbulo superior izquierdo, posiblemente inflamatorio. Aterosclerosis aórtica y coronaria.